Tomografía computada de tórax
Hallazgos: Vía aérea central permeable. Estructuras vasculares mediastínicas de trayecto y calibre normales. No se observa linfonodos mediastínicos aumentados de tamaño. Corazón de tamaño normal. Pericardio fino. En el lóbulo superior izquierdo se identifican dos pequeños nódulos sólidos de aproximadamente 2 mm de diámetro. No se observa derrame pleural. Catéter de quimioterapia con su extremo distal en vena cava superior.
Impresión: Pequeños nódulos pulmonares de naturaleza indeterminada.